Hallazgos:
Vía aérea principal permeable. Pequeñas atelectasias subsegmentarias bibasales. No se identifican imágenes de condensación ni nódulos pulmonares sospechosos. No se aprecia derrame pleural. Corazón de tamaño normal. Pericardio sin alteraciones. Grandes vasos mediastínicos de calibre normal. Ateromatosis aórtica. No se observan linfonodos mediastínicos aumentados de tamaño. Fracturas por aplastamiento de los cuerpos vertebrales de T10 y T12, sin cambios significativos.

Impresión diagnóstica:
Atelectasias subsegmentarias bibasales. Ateromatosis aórtica. Fractura por aplastamiento los cuerpos vertebrales T10 y T12.